HALLAZGOS: Artefactos de movimiento. Árbol tráqueo-bronquial principal permeable. Grandes vasos mediastínicos de trayecto y calibre normal. Calcificaciones parietales aorticas Imágenes parcheadas con densidad en vidrio esmerilado, bilaterales y difusas. Moderado derrame pleural bilateral, mayor a derecha. Linfonodos mediastínicos levemente aumentados de tamaño. Cardiomegalia. Cambios degenerativos de la columna dorsal.
IMPRESIÓN DIAGNÓSTICA: Los hallazgos descritos pueden estar en contexto de cuadro infeccioso o hemorragia alveolar. Derrame pleural bilateral. Ateromatosis aortica.